Hallazgos: Árbol traqueo bronquial principal permeable, con algunas secreciones en la tráquea. Pulmones moderadamente insuflados, sin imágenes de condensación. Dos pequeños nódulos calcificados en el segmento anterior del lóbulo superior derecho y en el segmento basal anterior derecho, sin cambios. No se observa nódulos sospechosos. Aumento de tejido adiposo extrapleural adyacente al segmento basal posterior del lóbulo inferior izquierdo que contacta la 11 costilla, sin reacción perióstica, levemente mayor que en estudio anterior. Corazón de tamaño normal. Pericardio sin alteraciones Grandes vasos mediastínicos de trayecto y calibre normal. Ateromatosis aórtica, algunas de ellas calcificadas. No se observan linfonodos mediastínicos aumentados de tamaño. Linfonodos hiliares izquierdos calcificados. Resalte cortical del arco posterior de la octava costilla izquierda que puede corresponder a una fractura. Esqueleto torácico sin lesiones infiltrativas evidentes.
Impresión: Examen sin evidencia de diseminación intratorácica de primario conocido. Ateromatosis aórtica.